TOMOGRAFÍA COMPUTADA DE TÓRAX

HALLAZGOS:
Árbol traqueo-bronquial principal permeable. Enfisema pulmonar leve paraseptal y trazas de centroacinar, de predominio en lóbulos superiores, que

IMPRESIÓN:
Pulmones sin imágenes de condensación. No se observan nódulos pulmonares de aspecto sospechoso mayores de 3 mm. Pequeño nódulo de 2 mm en segmento anterior del lóbulo inferior derecho (imagen 204), sin cambios, posiblemente benigno. Superficies pleurales y pericardio sin alteraciones. Tronco de la arteria pulmonar levemente aumentada de calibre, mide 32 mm. Corazón de tamaño normal. Calcificaciones en vasos coronarios. Grandes vasos mediastínicos de trayecto y calibre normales. Pequeña adenopatía hiliar izquierda de 11 mm, sin cambios. No se observan otros linfonodos mediastínicos aumentados de tamaño. Esqueleto torácico sin lesiones agresivas. Imágenes hipodensas hepáticas, posiblemente quistes. HALLAZGOS: Leve enfisema pulmonar, sin progresión significativa. Aumento de calibre de la arteria pulmonar. Ateromatosis de vasos coronarios. Pequeña adenopatía hiliar izquierda inespecífica, sin cambios.